Informe de TC de tórax

Hallazgos:
Tubo endotraqueal en posición adecuada. Línea venosa insinuándose en aurícula derecha. Sonda enteral avanzada hasta estómago. Se ha instalado un drenaje pleural pig tail en la base del hemitórax derecho. Se observa bien posicionado, sin embargo el derrame pleural no ha variado de tamaño. Se observa otros dos drenajes pleurales a derecha, uno con su extremo distal en el vértice y otro en el tercio medio. Foco de condensación en el lóbulo inferior izquierdo sin variaciones significativas. Escasa cantidad de líquido en el mediastino anterior compatible con cambios postquirúrgicos. Ha disminuido el enfisema subcutáneo de la pared torácica. Cámaras cardíacas de tamaño normal.